INFORME DE TC DE TÓRAX

HALLAZGOS:
Árbol tráqueo-bronquial principal permeable. Traqueocele derecho. Grandes vasos mediastínicos de trayecto y calibre normales. Aorta ascendente mide 29 mm, y su porción descendente alcanza los 23 mm. El tronco de la arteria pulmonar mide 33 mm. Cambios post-actínicos en el LSD. Se observan al menos 10 nódulos pulmonares el mayor de ellos de 9 mm de diámetro, en segmento anterior del LSI. Adenopatía hiliar derecha oval, homogénea, sin hilio graso, de 19 x 25 mm. En hilio izquierdo los linfonodos son prominentes. Pequeño foco atelectasico basal izquierdo. Patrón de atenuación en mosaico del parénquima Engrosamiento pleural paracisural derecho, de forma trapezoide, sin calcificaciones. No se observa derrame pleural. Algunos linfonodos mediastínicos menores de 9 mm. Corazón de tamaño normal. En relación al músculo pectoral derecho se observa imagen de partes blandas de morfología irregular que mide 10.5 x 3.3 cm que se extiende hacia posterior y superior con algunas adenopatías adyacentes de hasta 19 mm. Nódulo tiroideo izquierdo de 15 mm.

IMPRESIÓN:
Mastectomia derecha asociada a cambios posquirúrgicos. Nódulos pulmonares sólidos compatibles con implantes secundarios. Adenopatías hiliar derecha. Hallazgos compatibles con recidiva en la pared torácica derecha. Patrón de atenuación en mosaico del parénquima sospechoso de bronquiolitis constrictiva.